TC de tórax

Hallazgos:
Árbol tráqueo-bronquial principal permeable. Grandes vasos mediastínicos de trayecto y calibre normales. Pulmones adecuadamente insuflados. No se observa signos de condensación. Finas bandas atelectásicas bibasales, de menor cuantía que en estudio previo. No se observa derrame pleural ni neumotórax. Persiste lesión ovalada, paraaórtica izquierda, a la altura de D11, de leve menor tamaño que en estudio previo, antes medía 24 x 17 mm y actualmente mide 22 x 12 mm. en el mismo eje y nivel de corte comparativo. Corazón de tamaño normal.

Impresión:
Leve disminución de tamaño de la lesión paraaórtica izquierda, al comparar con estudio previo.